TC DE TÓRAX

HALLAZGOS:
Traquea y bronquios principales permeables, de calibre conservado. Parénquima pulmonar sin focos de condensación ni nódulos sospechosos. Fina banda atelectásica basal izquierda. Persisten las pequeñas densidades reticulares del segmento posterior del lóbulo superior derecho, sin cambios. No se observa derrame pleural. Dilatación de la vena ácigos y de su cayado, en contexto de ausencia de la vena cava inferior, descrita previamente. Existe un pequeño segmento suprahepático de VCI, el cual drena en la aurícula derecha. El resto de los grandes vasos mediastínicos son de calibre y trayecto conservados. No se observan linfonodos mediastínicos aumentados de tamaño. Esqueleto óseo torácico sin lesiones destructivas.

IMPRESIÓN:
Estudio sin variaciones respecto a exámenes previos.